Tomografía computada de tórax

Hallazgos:
Traquea y bronquios principales permeables, de calibre conservado. Han aparecido dos nódulos sólidos de 14 y 6 mm en los segmentos lateral y posterior del lóbulo inferior izquierdo . El mayor de los nódulos presenta un halo en vidrio esmerilado. Grandes vasos mediastínicos de calibre conservado, con placas calcicas parietales, sin cambios. Adenopatía subcarinal de 11 mm. de diámetro menor, sin cambios. Corazón de tamaño normal. Disminución del derrame pericárdico. No se observa derrame pleural. Esqueleto torácico sin lesiones. Nódulo tiroideo izquierdo hipodenso de 14 mm.

Impresión:
Las lesiones pulmonares del lóbulo inferior izquierdo son altamente sugerentes de aspergillosis invasiva.